Informe de TC de tórax

Hallazgos:
Árbol traqueo bronquial principal permeable. Conglomerado de adenopatías cervicales derechas con extensión hacia el mediastino superior, en situación paratraqueal derecha. Linfonodos mediastínicos aumentados de tamaño, paratraqueales superiores e inferiores, prevasculares, retrocrurales y epicárdicos. Linfonodos hiliares bilaterales aumentados de tamaño. Pequeños nódulos pulmonares bilaterales de aspecto inespecífico, el mayor de ellos de 6 mm en el segmento basal posterior del LID. Quiste pulmonar con contenido aéreo en el segmento basal lateral del LID, de 10 mm de diámetro. Focos aislados de densidades reticulares y en vidrio esmerilado en la periferia de ambos lóbulos inferiores, de aspecto inespecifico. No se observa derrame pleural. Corazón de tamaño normal. Grandes vasos mediastínicos de tamaño y trayecto conservado. No se observan lesiones óseas. Esplenomegalia de 18 mm. Colelitiasis. Adenopatías retroperitoneales.

Impresión:
Adenopatias mediastinicas e hiliares, compatibles con desorden linfoproliferativo. Pequeños nodulos pulmonares de naturaleza indeterminada. Esplenomegalia. Colelitiasis.